Informe de TC de tórax
Descripción de hallazgos: Árbol traqueo-bronquial principal permeable. Múltiples nódulos y masas pulmonares sólidos en ambos campos pulmonares, distribución al azar, el mayor de ellos ubicado en el segmento apical del lóbulo superior derecho mide 29 x 27 mm, todos presentan densidad heterogénea, con centro hipodenso, de aspecto necrótico. No se observa focos de condensación. Leve derrame pleural derecho asociado a finas atelectasias pasivas basales. Moderado derrame pericárdico. Corazón de tamaño normal. Ateromatosis cálcica coronaria. Dilatación del tronco de la arteria pulmonar, mide 32 mm. Ateromatosis cálcica aórtica y de vasos supraaórticos. Adenopatías cervical inferior izquierda, mediastínicas paratraqueales superiores derechas e inferiores bilaterales, subcarinales, hiliares izquierdas y derechas y en cadena mamaria interna izquierda, todas también con realce heterogéneo, la adenopatía cervical izquierda, de 27 mm, determina compresión de la vena yugular interna ipsilateral, la que se encuentra permeable. No se observa lesiones óseas infiltrativas. Pequeño nódulo hipodenso tiroideo derecho. Calcificaciones puntiformes mamarias izquierdas. Leve-moderada cantidad de líquido perihepático y periesplénico. Hígado de tamaño disminuido, de bordes romos, superficie nodular y estructura heterogénea. Litiasis renal izquierda, sin hidronefrosis.
Impresión: Múltiples nódulos y masas pulmonares sólidos y adenopatías mediastínicas, hiliares y cervical inferior izquierda, concordante con lesiones de aspecto metastásico de primario conocido. Leve derrame pleural derecho. Moderado derrame pericárdico. Dilatación del tronco de la arteria pulmonar. Ateromatosis aórtica y coronaria. Leve-moderada ascitis. Daño hepático crónico.